Informe de TC de tórax
Hallazgos: Vía aérea principal permeable. Engrosamiento bronquial difuso leve. Opacidades reticulares periféricas asociadas a bronquiectasias y bronquiolectasias por tracción con gradiente céfalo caudal y panalización en ambas bases, que ha aumentado discretamente respecto a estudio previo, principalmente en la base derecha y en el segmento apicoposterior de lóbulo superior izquierdo. No se observa focos de condensación ni nódulos sospechosos. Enfisema centrolobulillar leve y paraseptal sustancial sin cambios respecto a estudio previo. Superficies pleurales y pericardio sin alteraciones. Aorta ascendente de calibre aumentado, de 45 mm. Tronco de la arteria pulmonar, arco aórtico y aorta descendente de calibre conservado. Ateromatosis aórtica, de troncos supraaórticos y coronaria severa. Corazón de tamaño normal. Adenopatía paratraqueal inferior derecha sin cambios. Linfonodo subcarinal calcificado. No se observa lesiones óseas destructivas en el esqueleto torácico.
Impresión diagnóstica: Enfermedad pulmonar fibrosante con patrón de neumonía intersticial usual (UIP) asociada a enfisema pulmonar, con leve progresión respecto a estudio previo Ateromatosis aórtica y coronaria. Dilatación de aorta ascendente.